HALLAZGOS: Examen limitado por movimiento respiratorio. Vía aérea principal permeable. Engrosamiento bronquial e impactaciones mucosas en el lóbulo superior derecho. En este lóbulo se identifica densidades nodulares centrolobulillares, algunas con morfología en "árbol en brote". Atelectasia en banda crónica del segmento lateral del lóbulo medio. No se observa derrame pleural. Grandes vasos mediastínicos permeables y de calibre normal. Corazón de tamaño normal. Calcificación del anillo mitral. No se observa derrame pericárdico. Reservorio subcutáneo pectoral derecho, con extremo de catéter en la unión cavo atrial. Adenopatías axilares izquierdas de hasta 18 mm, hiliar derecha de 17 mm y otras pequeñas adenopatías en cadenas mamarias internas y paracardíaca derecha de hasta 6 mm. Compromiso osteolítico de arcos costales anteriores derechos, esternal y vertebral, con componente de partes blandas y colapso del cuerpo vertebral T12, con leve pérdida de alineamiento del muro posterior vertebral. Acentuados cambios degenerativos en columna cervical inferior.
IMPRESIÓN DIAGNÓSTICA: Signos de bronquiolitis infecciosa del lóbulo superior derecho. Adenopatías axilares izquierdas, hiliar derecha, en cadenas mamarias internas y paracardíaca derecha. Lesiones osteolíticas costales, esternales y vertebrales, con colapso del cuerpo vertebral T12.